Informe de TC de tórax

Hallazgos:
Vía aérea principal permeable. Bronquiectasia quística aislada en el segmento ápico posterior del lóbulo superior izquierdo y cilíndricas leves en el lóbulo medio. Pequeño foco de relleno alveolar en el segmento medial del lóbulo medio, periférico. No se observa derrame pleural ni nódulos pulmonares sospechosos. Grandes vasos mediastínicos de trayecto y calibre conservados. Corazón de tamaño normal. Linfonodos mediastínicos de tamaño normal. Tiroides aumentado de tamaño, de aspecto nodular. Nódulo calcificado de 5 mm. en la región mamaria derecha. Disminución difusa de la densidad hepática, compatible con esteatosis. Pequeño traqueocele póstero lateral derecho. Esqueleto óseo torácico sin lesiones destructivas. Pequeñas densidades nodulares menores de 3 mm. periféricas en el segmento posterior del lóbulo superior derecho, inespecíficas.

Impresión:
Bronquiectasia del lóbulo superior izquierdo y lóbulo medio. Pequeño foco de relleno alveolar inespecífico en el lóbulo medio. Bocio.